INFORME DE TC DE TÓRAX

HALLAZGOS:
Examen técnicamente adecuado, con buena opacificación de la arteria pulmonar y sus ramas. Defectos de llene en el árbol arterial pulmonar compatibles con trombos en ramas para el lóbulo inferior izquierdo. Tronco de la arteria pulmonar de 31 mm de diámetro. Cámaras cardiacas de tamaño conservado, con relación VD/VI < 1. Grandes vasos mediastínicos sin alteraciones. No se observan linfonodos mediastínicos aumentados de tamaño. Derrame pleural derecho leve a moderado. Pericardio sin alteraciones. Árbol traqueo-bronquial principal permeable. Foco de condensación en el aspecto basal posterior del LII. Nódulos y masas pulmonares distribuídoa al azar, la mayor de 38 mm en el segmento basal posterior del LII. Lesión focal en el cuerpo vertebral de T6 sugerente de hemangioma. En imágenes de abdomen superior se observan múltiples imágenes nodulares en el hígado de aspecto neoplásico, masas omentales de hasta 96 mm, ascitis y esplenomegalia de hasta 16,4 cm de diámetro mayor.

IMPRESIÓN DIAGNÓSTICA:
Tromboembolismo pulmonar agudo de rama para el lóbulo inferior izquierdo sin sobrecarga ventricular derecha. El foco de condensación podría corresponder a un área de infarto pulmonar. Controlar. Dilatación del tronco de la arteria pulmonar. Derrame pleural derecho de leve a moderada cuantía. Nódulos y masas pulmonares bilaterales de aspecto secundario. Múltiples lesiones focales hepáticas de aspecto neoplásico. Ascitis.